TC de tórax

Hallazgos:
Árbol tráqueo-bronquial principal permeable. Grandes vasos mediastínicos de trayecto y calibre normal. Aorta con calcificaciones parietales. Pulmones bien insuflados, sin sombras de condensación. Nódulo de 1 cm de diámetro en el segmento basal posterior del lóbulo inferior derecho. Nódulo de 0,45 cm de diámetro en el segmento basal anterior del lobulo inferior derecho. Densidades irregulares de aspecto residual en el vértice de ambos lóbulos superiores, mayor a izquierda. No se observa derrame pleural. En ventana aortopulmonar se observa linfonodo de 1 cm. de diámetro. Leve cardiomegalia. Esófago con contenido líquido en su interior. Estructura ósea sin alteraciones

Impresión:
Nodulos pulmonares de naturaleza indeterminada en los segmentos mencionados.